Informe de TC de tórax

Hallazgos:
Árbol traqueo bronquial principal permeable. No se observa imágenes de condensación ni nódulos sospechosos. Grandes vasos de calibre y trayecto conservados. Tronco de la arteria pulmonar mide 24 mm de diámetro. Corazón de tamaño conservado. Calcificación extensa de arterias coronarias. Calcificaciones parietales del arco aórtico. No se observa placas calcificadas en la aorta ascendente. No se observa derrame pleural. Pleura y pericardio sin alteraciones. Esqueleto torácico sin lesiones destructivas.

Impresión:
Ateromatosis aórtica y coronaria.